TC de tórax

Hallazgos:
Árbol tráqueo bronquial principal permeable. Bronquiectasias cilíndricas aisladas en el lóbulo inferior derecho. No se observa imágenes de condensación ni nódulos de carácter sospechoso. Algunas bandas parenquimatosas de aspecto residual en el pulmón basal derecho. Superficies pleurales y pericardio sin alteraciones. Corazón de tamaño normal. Calcificaciones en arterias coronarias. Grandes vasos mediastínicos permeables. Dilatación del tronco de la arteria pulmonar, mide 34 mm. Escasas placas de ateroma parcialmente calcificadas en la aorta descendente. No se visualiza linfonodos mediastínicos aumentados de tamaño. Esqueleto torácico sin lesiones destructivas evidentes. Nódulo hipodenso tiroideo derecho de 10 mm.

Impresión diagnóstica:
Dilatación de la arteria pulmonar. Ateromatosis aortocoronaria. Bronquiectasias del lóbulo inferior derecho.